INFORME DE TC DE TÓRAX
HALLAZGOS: Aorta y arteria pulmonar de calibre normales. No hay adenopatías mediastínicas, hiliares, ni supraclaviculares. Corazón de tamaño normal. Tráquea y bronquios principales permeables. Pulmones bien expandidos, sin áreas de consolidación ni nódulos. No observo derrame pleural ni derrame pericárdico.
IMPRESIÓN: Sin evidencias de diseminación torácica de primario conocido.